Informe de TC de tórax
Hallazgos: Aorta ascendente de calibre normal (33 mm) y sin calcificaciones. No observo calcificaciones en el plano valvular aórtico ni en la raíz. El arco aórtico presenta mínima calcificación, del techo y cara lateral izquierda. No observo dilatación ni calcificaciones significativas del segmento aórtico descendente. Corazón de tamaño global que impresiona conservado, calcificaciones de los tres vasos coronarios. Mínimo derrame pericárdico sin calcificación ni engrosamiento del pericardio. No observo contacto directo de estructuras cardiacas con la cara posterior del esternón, existiendo un plano adiposo de clivaje. No hay adenopatías mediastínicas. Tráquea y bronquios principales permeables, pulmones insuflados, con moderado enfisema. Nódulo de 4 mm subpleural en el segmento lingular inferior.
Impresión diagnóstica: Leve calcificación del arco aórtico. Ateromatosis coronaria calcificada. Pequeño nódulo pulmonar de aspecto indeterminado, se sugiere controlar con tomografía computada en un año.